Informe de TC de tórax
Hallazgos: Tráquea y bronquios principales permeables. Persisten algunas imágenes aisladas de implantación mucosa en el lóbulo superior derecho. No se observa foco de condensación ni nódulos. No se observa derrame pleural ni neumotórax. Grandes vasos mediastínicos de trayecto y calibre normales. Corazón de tamaño normal. No se observa linfonodos mediastínicos aumentados de tamaño.
Impresión: Examen sin evidencias de diseminación macroscópica intratorácica de enfermedad de base. INFORME PROTOCOLO SEGÚN RESIST. Lesiones target: no hay. Lesiones no target: no hay. Lesiones nuevas: no hay.